Informe de TC de tórax
Hallazgos: Examen técnicamente adecuado, con buena opacificación de la arteria pulmonar y sus ramas. No se observan defectos de llene en el árbol arterial pulmonar compatibles con trombos. Tronco de la arteria pulmonar de 27 mm de diámetro. Leve cardiomegalia, con relación VD/VI < 1. Grandes vasos mediastínicos sin alteraciones, con algunas placas calcicas apriétale- Árbol traqueo-bronquial principal permeable. En parénquima pulmonar se identifican innumerables nódulos sólidos heterogéneos bilaterales, de distribución difusa sugerentes de implantes secundarios, los mayores en segmento apical del LSD, con algunas pequeñas cavitaciones en su interior de 28 mm otra lesion en el mismo segmento de 38 mm, en segmento posterior del LSD de 24 mm y lingular inferior de 27 mm. Se observan también dos masas pulmonares, de aspecto neoplásico asociadas a engrosamiento pleural en relacion al aspecto posterior de la base pulmonar derecha de 82 x 23 mm y en el aspecto antero medial de la base izquierda de 75 x 35 mm Multiples adenopatias mediastínicas e hiliares prevasculares, pre traqueales, en ventana aorto pulmonar, para aorticas, subcarinales de hasta 24 mm de diámetro menor, presentan centro hipodenso sugerente de necrosis. Masa de partes blandas en manubrio esternal de 27 x 25 mm con expansión y destrucción cortical, se observa otras masas de partes blandas de similares características en relación al cuerpo vertebral C5, con extensión hacia articulaciones costo vertebrales, elementos posteriores y musculatura prevertebral y en el 11 y 12 arcos costales anteriores derechos.
Impresión: Examen sin evidencias de tromboembolismo pulmonar. Masas pulmonares bi basales de aspecto neoplásico asociadas a engrosamiento pleural e innumerables nódulos sólidos bilaterales y masas de partes blandas en manubrio esternal, 11 y 12 arcos costales derechos y cuerpo vertebral C5 este ultimo con extensión a elementos posteriores y musculatura prevertebral, sugerentes de implantes secundarios. Multiples adenopatias mediastínicas e hiliares.